TOMOGRAFÍA COMPUTADA DE TÓRAX

DESCRIPCIÓN DE HALLAZGOS:
Árbol traqueo-bronquial principal permeable. Pulmones presentan opacidades alveolares del lóbulo superior derecho y de las porciones declives de ambos lóbulos inferiores. Imágenes quísticas subpleurales de hasta 8 mm a derecha. Leve neumotórax izquierdo. No se aprecia neumotórax derecho, derrame pleural significativo ni derrame pericárdico. Corazón de tamaño normal. Grandes vasos mediastínicos de trayecto normales. El tronco de la arteria pulmonar mide 36 mm de calibre. No se observan linfonodos mediastínicos aumentados de tamaño. Fractura del tercio medio de la clavícula derecha de aspecto antiguo. Fractura del acromion derecho. Fractura del manubrio esternal en su aspecto posterior a derecha. Fractura del arco anterior y posterior de las primeras costillas, y del arco posterior de las segundas costillas. Fractura del arco posterior y del arco lateral de la cuarta a la séptima costillas izquierdas y del arco lateral octava costilla izquierda. Enfisema las partes blandas de la pared costal del hemitórax superior bilateral, y del hombro derecho.

IMPRESIÓN:
Las opacidades alveolares pulmonares dado el contexto puede corresponder a focos de contusión pulmonar. Leve neumotórax izquierdo. Múltiples fracturas según lo descrito.